INFORME DE TC DE TÓRAX
HALLAZGOS: Árbol tráqueo-bronquial principal permeable. Placas ateromatosas en las paredes aorticas. Vena cava izquierda persistente. Enfisema centrolobulillar y paraseptal, con compromiso predominante de los lobulos superiores. Pequeña densidad triangular de aspecto residual en el segmento apical del LSD. Nódulo de 6 mm en el segmento superior del lobulo inferior derecho. Nódulo de 4 mm en el segmento medial del lobulo medio. Nódulo subpleural de 5,7 mm en el lobulo superior izquierdo. No se observa derrame pleural. No se observa linfonodos mediastínicos aumentados de tamaño. Corazón de tamaño normal. Calcificaciones en arterias coronarias.
IMPRESIÓN: Enfisema pulmonar. Pequeños nódulos pulmonares de naturaleza indeterminada. Ateromatosis calcica aortica y coronaria.